INFORME DE TC DE TÓRAX

ANTECEDENTES:
Mieloma múltiple en tratamiento con quimioterapia y corticoides, Obs neumonía por PCP. Se cuenta con tomografía de diciembre de 2016.

DESCRIPCIÓN DE HALLAZGOS:
Vía aérea principal permeable. No se observa focos de condensación ni nódulos pulmonares sospechosos. Atelectasias subsegmentarias en língula y lóbulos inferiores. No se observa derrame pleural. Aumento de calibre del tronco de la arteria pulmonar, mide 31 mm. Placas de ateroma calcificadas parietales aórticas, en troncos supraaórticos y en arterias coronarias. Corazón aumentado de tamaño, con crecimiento de las cámaras izquierdas. No se observa derrame pericárdico. Linfonodos mediastínicos de tamaño normal. Aumento de tamaño de la glándula tiroides, con nódulos y calcificaciones bilaterales. Marcapasos en región pectoral izquierda con electrodos con extremos distales en aurícula y ventrículo derechos. Fracturas costales anteriores derechas no desplazadas, con signos de consolidación en evolución. No se observa lesiones óseas destructivas Lesión quística polilobulada en la cola pancreática, descrita en exámenes previos, de leve mayor tamaño.

IMPRESIÓN DIAGNÓSTICA:
Dilatación de la arteria pulmonar. Cardiomegalia. Bocio nodular. Lesión quística de la cola pancreática, de leve mayor tamaño.